Tomografía computada de tórax
Descripción de hallazgos: En comparación al examen anterior, el foco nodular del lóbulo superior derecho ha aumentado de tamaño agregándose nuevos focos de condensación y vidrio esmerilado asociado a engrosamiento del intersticio axial y periférico. Condensaciones con componente atelectásico del lóbulo medio y segmentos basales del lóbulo inferior derecho con respeto del segmento superior. Severo derrame pleural derecho que no estaba presente en el examen previo y que en su aspecto anterior presenta algunos contornos convexos sugerentes de loculación. Ha aparecido también un leve derrame pleural izquierdo. El parénquima pulmonar izquierdo muestra una pequeña banda atelectásica basal, sin otros cambios. La masa mediastínica compatible con el diagnóstico de referencia impresiona sin cambios significativos en este estudio no contrastado. También persisten sin variación las múltiples adenopatías mediastínicas descritas. Grandes vasos mediastínicos evaluables permanecen sin cambios. Contenido denso en el esófago.
Impresión: Aumento del compromiso pulmonar del lóbulo superior derecho respecto a examen previo. Condensaciones con componente atelectásico del lóbulo medio y segmentos basales del lóbulo inferior derecho. Derrame pleural bilateral severo a derecha con algunos signos de loculación Derrame pleural leve a izquierda. Resto del examen sin cambios significativos que consignar.